TOMOGRAFÍA COMPUTADA DE TÓRAX

HALLAZGOS:
Tráquea y bronquios de calibre normal, permeables. Pequeños nódulos en sólidos basales izquierdos de 4 mm (imágenes 223 y 222), sin cambios. Tenue patrón de atenuación en mosaico pulmonar bilateral. No hay evidencias de condensación. No se han agregado lesiones pleurales. Corazón de tamaño normal. Calcificación en anillo valvular mitral y plano valvular aórtico. Calcificación de arterias coronarias. Arteria pulmonar de calibre normal. Ateromatosis aórtica. No hay representación de la vena yugular interna derecha y la vena cava superior está disminuida de calibre, de pared engrosada, con pequeño trombo adherido a la pared, permeable. Pequeñas colaterales venosas en la pared torácica. Persisten linfonodos prevasculares de 8 mm, que no han variado respecto de controles previos. No se han agregado adenopatías mediastínicas ni axilares. Linfonodo paraesofágico izquierdo de 5 mm y paracardíaco derecho de 5 mm, sin variación. Leve disminución de tamaño de un linfonodo retrotraqueal. Reservorio quimioterapia en región pectoral izquierda, con extremo distal de catéter en vena cava superior. No se han agregado lesiones óseas destructivas.

IMPRESIÓN DIAGNÓSTICA:
Pequeños nódulos pulmonares en lóbulo inferior izquierdo, que no han variado respecto del control previo. Signos de trombosis crónica de venas cava superior y yugular interna derecha. Ateromatosis aortocoronaria.